INFORME DE TC DE TÓRAX

HALLAZGOS:
Tráquea y bronquios principales permeables. Múltiples nódulos pulmonares, que han aumentado de tamaño con respecto estudio previo, a modo de ejemplo un nódulo basal lateral del lóbulo inferior izquierdo mide 8,2 mm versus 6,5 mm estudio previo (imagen 184). Cambios postquirúrgicos con disminución de volumen y retracción parcial del lóbulo inferior izquierdo. Bandas atelectásicas en ambos lóbulos inferiores. Aorta torácica y arteria pulmonar de calibre normales. Múltiples linfonodos hiliares y en el mediastino paratraqueal y subcarinal, no mayores de 10 mm. No se demostró derrames pleural, ni pericárdico. Mastectomía izquierda.

IMPRESIÓN:
Nódulos pulmonares bilaterales, que han aumentado de tamaño con respecto a estudio previo. Poliadenopatías hiliares y mediastínicas.